Tomografía computada de tórax

Hallazgos:
Árbol traqueobronquial principal permeable. Algunas secreciones en la tráquea superior. Leve engrosamiento difuso de las paredes bronquiales. No se observa focos de condensación. Pequeño nódulo pulmonar sólido en el segmento anterior del lóbulo superior derecho, de 3 mm (imagen 134). También se identifica otro nódulo de forma poligonal en la cisura menor, de 7 mm (imagen 148), con aspecto de linfonodo pulmonar. Atelectasia parcial del lóbulo inferior derecho. Moderado derrame pleural derecho, sin signos de complicación. Corazón de tamaño conservado. Leve derrame pericárdico. Stents en arteria coronaria derecha. Grandes vasos mediastínicos de calibre y trayecto conservados. Ateromatosis cálcica de arterias coronarias, aorta torácica y vasos supraaórticos. Algunos linfonodos mediastínicos e hiliares derechos, no mayores de 10 mm. Esqueleto torácico sin evidencia de lesión traumática ni infiltrativa.

Impresión diagnóstica:
Pequeño nódulo pulmonar del lóbulo superior derecho, de naturaleza indeterminada. Moderado derrame pleural derecho. Derrame pericárdico leve. Ateromatosis cálcica de arterias coronarias, aorta torácica y vasos supraaórticos.